TOMOGRAFÍA COMPUTADA DE TÓRAX
DESCRIPCIÓN DE HALLAZGOS: Árbol tráqueo-bronquial principal permeable. Grandes vasos mediastínicos de trayecto y calibre normal. Pulmones bien insuflados, sin imágenes de condensación ni nódulos. No se observa derrame pleural. No se observa linfonodos mediastínicos aumentados de tamaño. Corazón de tamaño normal. Algunas calcificaciones parietales en arterias coronarias y pared aórtica.. Incidentalmente se observan lesiones focales hepáticas que podrían corresponder a quistes y signos de esteatosis hepática difusa.
IMPRESIÓN DIAGNÓSTICA: Aterosclerosis aórtica y coronaria. Quistes hepáticos. Esteatosis hepática difusa.